Hallazgos: Árbol traqueobronquial principal permeable. Pulmones adecuadamente insuflados. No se observa foco de condensación. Atelectasias subsegmentarias bibasales. Ha aparecido un nódulo sólido de 13 mm de diámetro en el segmento posterior del lóbulo superior derecho, marginado por tenue vidrio esmerilado. Leve derrame pleural izquierdo y mínimo derecho. Pericardio sin alteraciones. Regresión prácticamente total de la lesión de la pared torácica derecha en este estudio no contrastado, aun siendo visible del compromiso de la octava costilla en su aspecto posterior. Corazón de tamaño normal. Calcificaciones en vasos coronarios. Grandes vasos mediastínicos de trayecto y calibre normales. Placas calcificadas aórticas. No se observan linfonodos mediastínicos aumentados de tamaño. Cambios postquirúrgicos de estabilización de la columna cervicodorsal, con tornillos transpediculares y barras. Múltiple compromiso lítico difuso del esqueleto torácico, acorde con antecedentes. Catéter venoso yugular derecho con extremo distal en vena cava superior.
Impresión diagnóstica: Regresión prácticamente total de la lesión de la pared costal derecha. Múltiple lesiones líticas del esqueleto torácico, secundarias a enfermedad de base. Aparición de un nódulo pulmonar superior derecho, de aspecto sospechoso. Leve derrame pleural bilateral. Ateromatosis aorto coronaria.